TC DE TÓRAX

HALLAZGOS:
Árbol traqueo-bronquial principal permeable. Pequeña saliente de perfil traqueal anterior de 7 mm. Campos pulmonares sin imágenes de condensación ni nódulos. Bandas atelectásicas en base izquierda y lingula. Tenues imágenes lineales de aspecto cicatricial en ambos ápices. Superficies pleurales y pericardio sin alteraciones. No se observa derrame pleural. Corazón de tamaño normal. Placas de ateroma calcificadas coronarias. Grandes vasos mediastínicos de trayecto y calibre normales. No se observan linfonodos mediastínicos aumentados de tamaño. Esqueleto torácico sin lesiones traumáticas ni infiltrativas evidentes. Leve disminución de altura de cuerpos dorsales inferiores.

IMPRESIÓN DIAGNÓSTICA:
Estudio sin evidencias de diseminación torácica. Bandas atelectásicas en base izquierda y língula. Ateromatosis cálcica coronaria.